Informe de TC de tórax

Hallazgos:
Árbol tráqueo bronquial principal permeable. Pulmones sin focos de condensación. Persisten atelectasias subsegmentarias basales bilaterales y en lóbulo medio y en língula. Pequeño nódulo en el segmento anterior del lóbulo superior derecho de 3 mm, calcificado, sin cambios con respecto a examen previo. No se observa derrame pleural ni neumotórax. Pericardio sin alteraciones. Corazón de tamaño normal. Grandes vasos mediastínicos de trayecto y calibre conservados. Catéter de quimioterapia con reservorio en la región pectoral derecha y con extremo distal en aurícula derecha. No se observan linfonodos mediastínicos ni hiliares aumentados de tamaño. No se observan lesiones óseas traumáticas ni infiltrativas en el esqueleto torácico.

Impresión:
Examen sin evidencias de diseminación intratorácica de neoplasia primaria conocida. Disminución significativa de focos de relleno y vidrio esmerilado de aspecto inflamatorio infeccioso.